TC de tórax

Descripción de hallazgos:
Tráquea y bronquios principales permeables. Finas opacidades centrolobulillares agrupadas en el segmento posterior del LSD, probablemente focos de bronquiolitis. Leve dilatación cilíndrica de bronquios segmentarios y distales en ambos lóbulos inferiores, asociado a escasas opacidades peribronquiales. Atelectasias subsegmentarias en LM y língula. Superficies pleurales libres, sin derrame pleural. Corazón y vasos del mediastino de calibre y trayecto normales, calcificaciones aórticas y coronarias. Calcificación leve del plano valvular mitral. No observo alteración del pericardio. En la glándula tiroides se observa un nódulo calcificado en LD. Pequeña hernia hiatal por deslizamiento.

Impresión:
Pequeño foco con respecto de bronquiolitis en LSD. Leve dilataciones bronquiectásicas en ambos lóbulos inferiores. Nódulo tiroideo calcificado.